Tomografía computada de tórax

Hallazgos:
Árbol tráqueo bronquial principal permeable. Pulmones sin imágenes de condensación. Los pequeños nódulos pulmonares del lóbulo inferior derecho (imágenes 172, 198 y 232), el mayor de 4 mm, se mantienen sin cambios respecto al examen previo. No han aparecido otros nódulos. No se observa derrame pleural ni pericárdico. No se observa linfonodos mediastínicos aumentados de tamaño. Grandes vasos mediastínicos de calibre y trayecto normal. Corazón de tamaño conservado. Esqueleto torácico sin lesiones traumáticas ni destructivas. Pequeña hernia hiatal por deslizamiento.

Impresión diagnóstica:
Control de nódulos pulmonares del lóbulo inferior derecho, estables. Pequeña hernia hiatal.